TC de tórax
Hallazgos: Árbol tráqueo-bronquial principal permeable. Grandes vasos mediastínicos de trayecto y calibre normal. Pulmones bien insuflados, sin sombras de condensación. Escasas imágenes de enfisema centrolobulillar. Nódulo calcificado de 5 mm en el segmento anterior del lóbulo superior izquierdo. Nódulo calcificado de 2,4 mm en el segmento basal lateral del lóbulo inferior derecho. No se observa derrame pleural. No se observa linfonodos mediastínicos aumentados de tamaño. Corazón de tamaño normal.
Impresión: Enfisema pulmonar. Nódulos pulmonares calcificados.